Tomografía computada de tórax

Hallazgos:
Se logra adecuado contraste a nivel de arteria pulmonar y ramas segmentarias. Trombo de aspecto agudo en las ramas para los segmentos anterior del LSD, segmentos del lóbulo medio y segmentos basales de la arteria pulmonar derecha y rama lingular y ramas para los segmentos basales de la arteria pulmonar izquierda. Arteria pulmonar a nivel de la bifurcación de calibre normal. Cámaras cardiacas de tamaño normal, con leve rectificación del septo interventricular que puede estar en contexto de sobrecarga ventricular. Relación VD/VI menor a 1. Árbol tráqueo-bronquial principal permeable. Estenosis ateromatosa de un 50% del segmento proximal cercano al origen de la arteria subclavia izquierda. Ateromatosis cálcica de arco aórtico. Resto de los grandes vasos mediastínicos de trayecto y calibre normal. Catéter venoso central subclavio izquierdo con extremo distal en vena cava superior. Pulmones bien insuflados, Foco de ocupación del espacio aéreo del segmento basal posterior derecho que puede corresponder a un área de infarto pulmonar. Extenso enfisema centrolobulillar y paraseptal mayor a derecha. Extenso engrosamiento nodular, circunferencial de la pleura parietal y visceral que infiltra el plano adiposo epipericárdico derecho, contactando al pericardio parietal, la pared torácica anterior, mediastino y el diafragma derecho, de aspecto neoplásico, asociado a derrame pleural loculado lateral y posterior. Adenopatías hiliares derechas, mediastínicas subcarinales, paratraqueales inferiores derechas e izquierdas. Esqueleto torácico sin lesiones destructivas.

Impresión:
Tromboembolismo pulmonar agudo con algunos signos de sobrecarga del ventrículo derecho. Extenso engrosamiento pleural derecho de aspecto neoplásico asociado a derrame loculado. Adenopatías mediastínicas e hiliares derechas. Estenosis ateromatosa de un 50% del segmento proximal de la arteria subclavia izquierda. Enfisema pulmonar. Ateromatosis aórtica.